TC de tórax

Hallazgos:
Examen técnicamente limitado por artefactos de movimiento. Árbol traqueo bronquial principal permeable. Derrame pleural de moderada cuantía bilateral, sin signos de loculación. Condensación de los segmentos basales de ambos lóbulos inferiores probablemente atelectásico, secundario al derrame pleural. No se observa neumotórax. Aorta torácica dilatada de un diámetro máximo de 47 mm, con calcificaciones parietales y a nivel del anillo valvular. Tronco de la arteria pulmonar de hasta 37 mm. Troncos arteriales supraaórticos de calibres normales y permeables. Corazón aumentado de tamaño, sin derrame pericárdico. Calcificaciones coronarias. No se identifican adenopatías mediastínicas. En cortes abdominales superiores se observan algunas formaciones quísticas renales derechas.

Impresión:
Derrame pleural bilateral de moderada cuantía asociado a condensación probablemente atelectásica de ambos lóbulos inferiores. Dilatación de la aorta torácica. Signos de hipertensión pulmonar. Ateromatosis calcica aortica y coronaria.